HALLAZGOS:
Árbol traqueo bronquial principal permeable. Pulmones bien insuflados, sin imágenes de condensación ni nódulos pulmonares mayores a 4 mm. Superficies pericárdicas y pleurales sin alteraciones. Corazón de tamaño normal. Con relación VD - VI menor a 1. Tronco de la arteria pulmonar aumentado de calibre hasta 35 mm. También se observa dilatación de arterias segmentarias. Persisten los defectos de llene en el árbol arterial pulmonar, compatible con trombos que compromete el lóbulo medio segmento superior y basal del lóbulo inferior derecho y segmentos basales del lóbulo inferior izquierdo, de menor extensión que en el estudio previo, con recanalización parcial. Aorta de calibre normal. Catéter de quimioterapia ubicado en región pectoral izquierda con extremo distal en aurícula derecha. No se observan linfonodos mediastínicos aumentados de tamaño. Tiroides sin alteraciones.

IMPRESIÓN:
Examen sin hallazgos sugerentes de compromiso infeccioso en el tórax. Tromboembolismo pulmonar bilateral con persistencia de trombos segmentarios. Dilatación arterial pulmonar sospechoso de hipertensión pulmonar.